TC DE TÓRAX

Antecedentes clínicos de Ca de colon en etapa 4 en control. Se dispone tomografía computada previa del 3 de octubre del 2018 para comparar. Hallazgos. Tráquea y bronquios de calibre normal, permeables. Nódulo en segmento apical del lóbulo superior derecho, menor a 5 mm sin cambios significativos (imagen 65). No se han agregado otras lesiones nodulares pulmonares ni áreas de condensación. Banda atelectásica subsegmentaria en língula. No hay evidencias de derrame pleural. Corazón de tamaño normal. Arteria pulmonar de calibre conservado. Aorta de calibre y trayecto normales. Catéter venoso subclavio derecho con extremo distal en vena cava superior. Persisten adenopatía paracardíacas que miden hasta 12 mm en la actualidad y miden previamente 15 mm. Pequeñas calcificaciones en su espesor, probablemente fenómenos postratamiento. No se han agregado nuevas adenopatías mediastino. No se han agregado lesiones óseas.

IMPRESIÓN:
Menor tamaño de adenopatías en mediastino respecto del control tomográfico previo. Nódulo indeterminado en el lóbulo superior derecho. Resto sin cambios